Descripción de hallazgos:
Árbol traqueo bronquial principal permeable. En el parénquima pulmonar se advierten múltiples nódulos no calcificados, de pequeño tamaño, correspondientes a nódulos de 2 mm en el segmento anterior del lóbulo superior izquierdo, dos nódulos de 2 mm en el segmento superior del lóbulo inferior izquierdo, un nódulo de 3 mm en el segmento basal lateral de este mismo lóbulo, un nódulo lineal de 2 mm en segmento basal anterior del lóbulo inferior derecho. En el segmento posterior del lóbulo superior derecho, en situación paracisural se observa dos opacidades peribronquiales mal delimitadas, que pueden corresponder a pequeños focos de condensación. No observo adenopatías mediastínicas. Aorta y arteria pulmonar de calibre normal. Vía venosa central por vía yugular interna derecha con extremo distal insinuado en la aurícula derecha. Derrame pericárdico laminar. Corazón de tamaño normal. Algunos defectos de fusión de los elementos posteriores en vértebras dorsales altas. No observo derrame pleural.

Impresión:
Control de sarcoma, múltiple nódulos pulmonares de aspecto tomográfico indeterminado y pequeños focos de distribución peribronquial, estos últimos pudieran ser de origen infeccioso.